INFORME DE TC DE TÓRAX
HALLAZGOS: Se compara con TAC previo del 12/08/2010. Se aprecia importante disminución de tamaño de las adenopatías axilares , mediastínicas e hiliares bilaterales. Han aparecido sendos focos de condensación en segmentos basales de los lóbulos inferiores. A derecha se observa un derrame pleural laminar. El árbol traqueo bronquial principal se observa permeable. Línea venosa en vena cava superior. Sonda enteral avanzada hasta abdomen. Tubo endotraqueal en posición adecuada.